Hallazgos:
Vía aérea principal permeable. Traqueostomía, bien posicionada. Pulmones sin imágenes de condensación ni nódulos de carácter sospechoso. Bandas atelectásicas bibasales. No se observa derrame pleural ni neumotórax. Grandes vasos mediastínicos permeables, dilatación del tronco arteria pulmonar, mide 36 mm. Corazón de tamaño conservado, no se observa derrame pericárdico. Stent en arteria coronaria DA y calcificaciones en arterias coronarias. Prácticamente se ha resuelto por completo la colección mediastínica anterior izquierda. No se observa adenopatías. Sonda enteral avanzada a abdomen. Catéter yugular izquierdo con extremo distal en vena cava superior y catéter epicutáneo izquierdo con extremo en vena braquiocefálica izquierda. No se observa lesiones óseas torácicas de carácter agresivo.